TC de tórax

Hallazgos:
Examen artefactuado que limita la evaluación del parénquima pulmonar. Árbol tráqueo-bronquial principal permeable. Grandes vasos mediastínicos de trayecto normal y calibre normal alto. Extensa ateromatosis calcica de arterias coronarias, aorta toráxica y vasos supraoórticos. Tenues opacidades en vidrio esmerilado bilateral. Foco de relleno alveolar en el segmento apical del LSD Leve derrame pleural bilateral asociado a condensación de ambas bases pulmonares, mayor a izquierda. No se observa linfonodos mediastínicos aumentados de tamaño. Linfonodos axilares calcificados. Corazón de tamaño normal. Acentuada hipercifosis dorsal asociada a cambios degenerativos en columna dorsal.

Impresión:
Opacidades en vidrio esmerilado y de relleno alveolar inespecíficas que pudiesen estar en el contexto de una patología inflamatoria - infecciosa. Leve derrame pleural bilateral. Ateromatosis calcica de aorta y arterias coronarias.